TC de tórax
Hallazgos: Vía aérea principal permeable. Atelectasia secuelar con bronquiectasias varicosas y quísticas del segmento apicoposterior izquierdo. Retículo y vidrio esmerilado subpleural de predominio en lóbulos inferiores, asociado a bronquiolectasias por tracción, sin panalización. Enfisema paraseptal leve. No se observan nódulos sospechosos ni imágenes de condensación. Pequeño nódulo sólido de 5 mm periférico en el segmento anterior del lóbulo superior izquierdo, inespecífico. Superficies pleurales y pericardio sin alteraciones. Grandes vasos mediastínicos de calibre conservado. Corazón de tamaño normal. Stent en segmento proximal de la coronaria DA. Ateromatosis coronaria. No se observa linfonodos aumentados de tamaño en el mediastino. No se observa lesiones óseas destructivas en el esqueleto torácico. Leve acuñamiento anterior de cuerpo vertebral de T7. Pequeña hernia hiatal por deslizamiento. Nódulo hipodenso exofítico renal derecho de 55 mm, posiblemente quiste.
Impresión: Atelectasia cicatricial parcial del lóbulo superior izquierdo. Signos de enfermedad pulmonar difusa, algunos elementos de fibrosis, con patrón de probable neumonía intersticial usual. Ateromatosis coronaria. Pequeña hernia hiatal.